Hallazgos: Tráquea y bronquios principales permeables. No se observa focos de condensación ni nódulos de carácter sospechoso. Mínima progresión de las opacidades reticulares periféricas de predominio basal asociadas a engrosamiento septal, bronquiectasias y bronquiolectasias por tracción al comparar estudio actual con el de agosto de 2017. Las opacidades en vidrio esmerilado de similar distribución no muestran cambios significativos. No se observa panalizaciòn. No se observa derrame pleural. Pericardio sin alteraciones. Grandes vasos mediastínicos de calibre y trayecto conservados. Pequeña placa ateromatosa calcificada en aorta. Corazón de tamaño normal. Las pequeñas adenopatías en mediastino y en ambos hilios pulmonares de hasta 10 mm, no muestran cambios. Esqueleto torácico sin lesiones de aspecto infiltrativo ni destructivo evidentes.
Impresión diagnóstica: Control de enfermedad pulmonar intersticial fibrótica consistente con UIP, con mínima progresión al comparar serie de exámenes previos disponibles. Las adenopatías mediastínicas e hiliares no muestran cambios. Leve ateromatosis aórtica.